Hallazgos: Árbol tráqueo-bronquial principal permeable. Grandes vasos mediastínicos de trayecto y calibre normal. Pulmones bien insuflados, sin sombras de condensación. Engrosamiento pleural apical bilateral Nodulos pulmonares bilaterales sin cambios. No se observa derrame pleural. No se observa linfonodos mediastínicos mayores a 10 mm. Corazón de tamaño normal. Espondilosis dorsal.
Impresión diagnóstica: Linfonodos en segmentos apical y medial derechos y apico-posterior y lingular izquierdos de carácter indeterminado. No hay variación significativa de tamaño con respecto a tomografía previa.